Descripción de hallazgos: Atelectasia global del lobulo inferior izquierdo, con amputación del extremo distal del bronquio lobar inferior izquierdo y sus bronquios segmentarios, por una masa central cuyos bordes se confunden con el parénquima pulmonar atelectásico. La arteria interlobar izquierda también se observa amputada por la masa antes descrita. Se observa algunas calcificaciones puntiformes en el espesor de la masa. Numerosos nódulos pulmonares bilaterales, los mayores de aproximadamente 15 mm de diámetro. Adenopatía subcarinal de 3 cm. de diámetro. Adenopatía paratraqueal inferior izquierda de 2,4 cm. También se observa algunos linfonodos paratraqueales inferiores izquierdos y aorto pulmonares, menores de 10 mm en el eje menor. Corazón de tamaño normal. Derrame pericardico laminar. Adenopatías paracardíacas izquierdas, la mayor de aproximadamente 10 mm. Pequeño derrame pleural izquierdo.
Impresión: Masa central del lobulo inferior izquierdo con atelectasia global de este lóbulo. Nódulos pulmonares bilaterales compatibles con metástasis. Adenopatías mediastinicas subcarinales y paratraqueales inferiores izquierdas.